INFORME DE TC DE TÓRAX

HALLAZGOS:
Numerosos nódulos pulmonares. No contamos con TAC Tórax previo para comparar. Los de mayor tamaño se ubican en: Segmento apical del lóbulo superior derecho de 2.5 cm. de diámetro. Segmento anterior del lóbulo superior izquierdo de 2.7 cm. Segmento anterior del lóbulo superior izquierdo de 2.4 cm. Dos nódulos de 1.9 y 1.8 cm. de diámetro en el segmento superior del lóbulo inferior derecho. Nódulo de 6.8 cm. en el segmento basal antero-medial del lóbulo inferior izquierdo. Nódulo de 3.2 cm. en el segmento basal posterior del lóbulo inferior derecho. El árbol tráqueo bronquial principal se observa permeable. No se observa linfonodos mediastínicos aumentados de tamaño. Atelectasia cicatricial con bronquiectasias por tracción en el segmento anterior del lóbulo superior derecho. Grandes vasos mediastínicos sin alteraciones salvo algunas placas calcificadas en las paredes aórticas. Corazón de tamaño normal. Varias lesiones focales escleróticas vertebrales, las de mayor tamaño en el cuerpo vertebral de T9, T11 y T12. También se observa lesión esclerótica focal en el arco posterior de la tercera costilla izquierda.

IMPRESIÓN DIAGNÓSTICA:
Metástasis pulmonares y óseas.